INFORME DE TC DE TÓRAX
DESCRIPCIÓN DE HALLAZGOS: Vía aérea principal permeable. Enfisema pulmonar paraseptal sustancial y centrolobulillar moderado, con bulas de hasta 5,6 cm en el lóbulo inferior derecho. Opacidades reticulares periféricas bibasales, mayores en los lóbulos inferiores, asociadas a bronquiectasias y bronquiolectasias por tracción y algunos quistes pulmonares. Vidrio esmerilado y pequeños focos de condensación periféricos en los segmentos apicoposterior y lingular del lóbulo superior izquierdo y, en menor medida, superior y basal lateral del lóbulo inferior izquierdo. No se identifica nódulos pulmonares de carácter sospechoso. Grandes vasos mediastínicos permeables y de calibre conservado. Placas de ateroma parietales calcificadas y no calcificadas aórticas y en troncos supraaórticos. Corazón de tamaño normal, leve adelgazamiento hipodenso de la región apical del VI, no se observa derrame pericárdico. Calcificaciones en arterias coronarias y cambios de cirugía de revascularización miocárdica. Pequeña hernia hiatal por deslizamiento. No se observa derrame pleural ni adenopatías. Linfonodo subcarinal calcificado. Sin lesiones óseas de carácter agresivo. Cambios degenerativos vertebrales y alambres de esternotomía.
IMPRESIÓN: Vidrio esmerilado pulmonar izquierdo, de aspecto inflamatorio. Enfisema asociado a fibrosis pulmonar. Ateromatosis aortocoronaria. Secuela de infarto apical del VI.